Hallazgos: Marcapasos subcutaneo posicionado en región pectoral derecha, con electrodos distales en aurícula derecha y ventrículo derecho. Electrodos de marcapasos antiguo, posicionados en región pectoral izquierda con extremos distales en aurícula derecha y ventrículo derecho. Árbol traqueobronquial principal permeable. No se observa focos de consolidación pulmonar. En segmento superior del LII, se observa banda cicatricial de aspecto residual , con algunos pequeños nódulos calcificados en su trayectoria. Pequeña banda en segmento posterior del LII, inespecífica. Nódulo subsólido de aproximadamente 3 mm en segmento basal posterior del LID (Imagen 181). Opacidades lineares subpleurales posteriores, que se modifican parcialmente en posición prono. Superficie pleural y pericárdica sin alteraciones. Corazón de tamaño normal. Grandes vasos mediastínicos de grosor y trayecto normales. Ateromatosis aorticas y en coronaria izquierda. No se observa masa en mediastino anterior. No se observan linfonodos aumentados de tamaño. Linfonodos calcificados subaortico, subcarinales, hiliar izquierdo y paraaortico izquierdo. Cambios degenerativos en columna dorsal.
Impresión: Sin imagen sugerente de timoma. Bandas de aspecto cicatricial antiguas en lóbulo inferior izquierdo, probablemente de origen infeccioso. Nódulo subsólido en segmento basal posterior del lóbulo inferior derecho, inespecífico. Ateromatosis aorto-coronaria.